INFORME DE TC DE TÓRAX

DESCRIPCIÓN DE HALLAZGOS:
Tubo endotraqueal con su extremo distal a 2 cm de la carina. Línea venosa en vena cava superior. Focos de condensación basales de ambos lóbulos inferiores. No se observa derrame pleural. Arteria pulmonar de calibre normal. Placas ateromatosas en el arco aórtico. No se observa linfonodos mediastínicos aumentados de tamaño. Importante aumento de tamaño de la glándula tiroidea,.

IMPRESIÓN DIAGNÓSTICA:
Bocio. Ateromatosis cálcica aórtica. Focos de condensación periféricos en ambos lóbulos inferiores, posiblemente por fenómenos hipoventilatorios.